Hallazgos: Examen parcialmente limitado por menor opacificación de la arteria pulmonar y sus ramas, dada las condiciones clínicas del paciente, en estas condiciones: No se observan defectos de llene en el árbol arterial pulmonar compatibles con trombos. Dilatación del tronco de la arteria pulmonar, mide 31 mm de diámetro. Cámaras cardiacas de tamaño conservado, con relación VD/VI < 1. Leve adelgazamiento apical del VI, persiste trombo intracavitario de 12 mm, visualizado en exámenes previos. Ateromatosis cálcica coronaria. No se observa derrame pericárdico. Aorta de calibre y trayecto normal, con placas parietales parcialmente calcificadas. Arteria subclavia derecha aberrante como variante anatómica conocida. Ateromatosis calcificada coronaria. Extensos y múltiples conglomerados adenopáticos mediastínicos e hiliares, con centro hipodenso en su interior, de aspecto neoplásico, que determinan amputación del bronquio fuente izquierdo. Leve derrame pleural derecho. Marcado aumento del número y tamaño de los nódulos pulmonares bilaterales conocidos, algunos de ellos parcialmente confluentes, determinando masas de hasta 77 mm, en el lóbulo medio. Esqueleto torácico sin lesiones de aspecto agresivo. En las imágenes del hemiabdomen superior se identifica hígado aumentado de tamaño, de aspecto heterogéneo con algunas áreas hipodensas en su interior, con prominencia de la convexidad del lóbulo hepático izquierdo.
Impresión: Examen sin evidencias de tromboembolismo pulmonar. Marcada progresión del compromiso metastásico pulmonar conocido, con aumento del número y tamaño de los nódulos algunos de ellos parcialmente confluentes constituyendo masas. Adenopatías mediastínicas, que impresionan de aspecto neoplásico. Implantes secundarios hepáticos. Leve derrame pleural derecho Leve dilatación del tronco arteria pulmonar. Secuelas de infarto al miocardio apical izquierdo, con dilatación aneurismática y trombo intracavitario, sin variaciones significativas. Ateromatosis cálcica de las arterias coronarias.